TC de tórax

Hallazgos:
Se logra adecuado contraste a nivel de arteria pulmonar y sus ramas segmentarias. No se identifican defectos de llene endoluminales compatibles con trombos. Arteria pulmonar de calibre normal, mide hasta 26 mm de diámetro máximo. La relación ventrículo derecho - ventrículo izquierdo es menor a 1 y no se observa desviación del tabique interventricular hacia la izquierda. Aorta torácica y troncos arteriales supra aorticos de calibre normales y permeables. Corazón de tamaño normal, sin derrame pericardico. Árbol tráqueo-bronquial principal de calibre normal y permeable. Pulmones bien insuflados, sin condensación ni nódulos. No hay derrame pleural ni neumotórax. Se observan linfonodos aumentados de tamaño, de hasta 14 mm, parcialmente confluentes, cervicales inferiores, en ambas cadenas yugulares inferiores, paratraqueales derechos y en mediastino anterior. Calculo de 3 mm no obstructivo en riñon derecho.

Impresión:
Examen negativo para tromboembolismo pulmonar actual. Adenopatías mediastínicas parcialmente confluentes, considerar dentro de los diagnósticos diferenciales implantes secundarios o un síndrome linfoproliferativo.